Descripción de hallazgos: Arteria pulmonar de calibre normal, permeable al igual que sus ramas intra pulmonares no demostrándose imagen de tromboembolismo. La masa pulmonar del lóbulo superior derecho con invasión mediastínica permanece de similar tamaño, y la inyección de contraste demostró áreas hipodensas que probablemente corresponden a necrosis en su interior. Determina una estenosis filiforme de la vena cava superior la cual se demuestra permeable con el paso del medio contraste endovenoso. Derrame pleural derecho loculado, en el espesor del cual se reconoce un engrosamiento irregular de las hojas pleurales, con espesores de hasta 13 mm, de aspecto neoplasico. No han variado los nódulos pulmonares, ni los signos de linfangitis a derecha. Resto del estudio sin variación significativa.
Impresión: Sin evidencia de tromboembolismo pulmonar. Neoplasia pulmonar avanzada, con masa de aspecto infiltrativa del lóbulo superior derecho, con extensión al mediastino, la cual determina estenosis de la vena cava superior. Aspecto de implantes pleurales a derecha. Resto del estudio sin variación.